Hallazgos:
Árbol tráqueo-bronquial principal permeable. Pulmones bien insuflados, sin sombras de condensación. Enfisema paraseptal y centrolobulillar leve de predominio en lóbulos superiores con bulas de hasta 2 cm. Nódulo calcificado de 2 mm en segmento basal posterior de lóbulo inferior derecho. No se observa derrame pleural. No se observa linfonodos mediastínicos aumentados de tamaño. Corazón de tamaño normal. Dilatación de aorta ascendente leve.

Impresión:
Enfisema pulmonar. Leve dilatacion de aorta ascendente.